Descripción de hallazgos: Vía aérea principal permeable. No se observa imágenes de condensación. No se observa derrame pleural ni neumotórax. Grandes vasos mediastínicos de trayecto y calibre normales. Corazón de tamaño normal. No se observa linfonodos mediastinicos mayores de 10 mm. Pequeños nódulos pulmonares subpleurales de hasta 3 mm, que probablemente correspondan a linfonodos intrapulmonares.
Impresión: Examen sin hallazgos significativos.